TC de tórax
Hallazgos: Árbol traqueo-bronquial principal permeable. No se observan focos de condensación. Persisten nódulos pulmonares bilaterales espiculados descritos en estudios previos, sin cambios significativos en morfología o tamaño. No se observa derrame pleural ni neumotórax. Corazón de tamaño normal. Pericardio sin alteraciones. Grandes vasos mediastínicos de trayecto y calibre normales. Leve aumento de calibre de la arteria pulmonar de 29 mm. Aorta ascendente de 34 mm y Aorta descendente de 29 mm. Persiste engrosamiento parietal en tercio medio del esófago, sin cambios significativos. No se observan linfonodos mediastínicos aumentados de tamaño. Mastectomía radical derecha. Hemangioma de cuerpo vertebral
Impresión: Nódulos pulmonares bilaterales estables. Engrosamiento parietal esofágico sin cambios. Ateromatosis aórtica.